Hallazgos: Árbol tráqueo-bronquial principal permeable. Pulmones bien insuflados, sin imágenes de condensación. Nódulo subpleural triangular de 4 mm, en segmento lateral de lóbulo medio con aspecto de linfonodo intrapulmonar. No se observa derrame pleural. Grandes vasos mediastínicos de trayecto y calibre normal. Ateromatosis aórtica y de arterias coronarias. No se observa linfonodos mediastínicos aumentados de tamaño. Corazón de tamaño normal.
Impresión: Examen sin evidencia de diseminación torácica. Nódulo subpleural derecho de aspecto benigno. Ateromatosis aórtica y de arterias coronarias